TC de tórax
Descripción de hallazgos: Aorta torácica de trayecto y calibre normal en todos sus segmentos. No se identifican imágenes de disección ni imágenes sugerentes de hematoma intramural. Ateromatosis calcificada y no calcificada leve de la aorta torácica descendente, con placas marginales, sin imágenes que sugieran úlceras. El resto de los grandes vasos mediastínicos son de trayecto y calibre habitual. Tronco de la arteria pulmonar mide 21mm de diámetro. Corazón de tamaño normal. No se observa derrame pericárdico. Algunas calcificaciones coronarias. Linfonodos mediastínicos de tamaño normal. Superficies pleurales sin alteraciones. Árbol traqueo-bronquial principal permeable. Pulmones adecuadamente insuflados, sin imágenes de condensación. Nódulo sólido de 5 mm en el segmento basal posterior del lóbulo inferior derecho (imagen 211). Finas bandas atelectásicas subsegmentarias en la base pulmonar izquierda y en el lóbulo medio. Esqueleto torácico sin lesiones de aspecto agresivo. Lesión nodular de 19 mm en el tejido celular subcutáneo de la región dorsal derecha, con densidad líquida. En las porciones visibles del abdomen se identifica un quiste renal izquierdo de 48 mm, parcialmente visualizado.
Impresión diagnóstica: Leve ateromatosis aórtica. Ateromatosis coronaria. Pequeño nódulo sólido del LID, indeterminado. Lesión quística del tejido celular subcutáneo dorsal derecho. Quiste renal izquierdo, parcialmente visualizado.